Descripción de hallazgos: Árbol tráqueo-bronquial principal permeable. Grandes vasos mediastínicos de trayecto y calibre normal. Pulmones bien insuflados. En segmento basal posterior izquierdo y en relación a focos de fracturas costales, se observa un área de condensación asociado pequeño derrame pleural. No se observa linfonodos mediastínicos aumentados de tamaño. Hernia hiatal. Corazón de tamaño normal.
Impresión: Foco de contusión pulmonar basal izquierdo, asociado a fracturas costales ipsilaterales. Hernia hiatal.